Tomografía computada de tórax

Hallazgos:
Tráquea y bronquios principales permeables. Pulmones insuflados, sin imágenes de condensación ni nódulos. Fina banda atelectásica en lóbulo superior izquierdo. Aorta y arteria pulmonar de calibre normal. Corazón aumentado de tamaño. No hay derrame pleural ni pericárdico. No observo adenopatías.

Impresión diagnóstica:
Discreta cardiomegalia.